Tomografía computada de tórax
Hallazgos: Árbol traqueo-bronquial principal permeable. Marcado engrosamiento bronquial difuso.. Pulmones hipo insuflados. Numerosas opacidades lineales reticulares intersticiales bilaterales de predominio basal y subpleural con gradiente apico basal asociado a numerosas bronquiectasias predominantes en lóbulos inferiores y medios y bronquioloectasias por tracción en lóbulos superiores y elementos de panalización. Moderado enfisema centrolobulillar y paraseptal con mayor compromiso en lóbulos superiores. Engrosamiento pleural apical izquierdo de aspecto cicatricial asociado a elementos de panalización. Pericardio sin alteraciones. Corazón de tamaño normal. Grandes vasos mediastínicos de trayecto y calibre conservados. Placas ateromatosas en arco y aorta descendente. Numerosas adenopatías mediastínicos, las de mayor tamaño paratraqueales superiores e inferiores, paraórticas, subcarinales y perihiliares, de hasta 13mm. Esqueleto torácico sin lesiones traumáticas ni infiltrativas evidentes.
Impresión diagnóstica: Enfermedad pulmonar intersticial difusa con elementos de fibrosis compatible con patrón UIP. Extenso enfisema pulmonar. Linfoadenopatías mediastínicas. Ateromatosis aórtica.